TC de tórax

Descripción de hallazgos:
Arbol traqueo bronquial principal permeable, con engrosamiento bilateral difuso. Varios nódulos calcificados pulmonares, el mayor de 11 mm en el segmento apical del lóbulo superior derecho. A derecha se observan cuatro nódulos no calcificados, de hasta 5 mm, tres en el segmento lateral del lóbulo medio y uno en el segmento superior del lóbulo inferior derecho. A izquierda se observan tres nódulos de hasta 5 mm, uno en el segmento lingular del lóbulo superior y dos en el segmento basal lateral y basal antero medial del lóbulo inferior. No se observa focos de condensación. No se observa derrame pleural ni pericárdico. Vasos mediastinicos de calibre normal. Múltiples placas ateromatosas aórticas marginales calcificadas y en tronco supra aórticos. Calcificaciones coronarias, de válvula aórtica y calcificacion severa del anillo de la válvula mitral. Linfonodos mediastínicos de tamaño normal. Nódulo tiroideo izquierdo hipodenso, de 9 mm. Cambios degenerativos de columna dorsal.

Impresión diagnóstica:
Nódulos pulmonares bilaterales de aspecto indeterminado. Ateromatosia aórtica y coronaria. Calcificaciones de valvula aórtica y mitral. Nódulo tiroideo izquierdo. Signos inflamatorios bronquiales.